TC de tórax
Hallazgos: Se observan defectos de llene endovasculares a nivel de ramas de segmentos apical y anterior del LSD, segmento medial del lóbulo medio, segmentos basal lateral y basal posterior de ambos lóbulos inferiores. Arteria pulmonar de 26 mm de diámetro. Relación VD/VI menor a 1. Ambos valores en rango normal. Árbol traqueo-bronquial principal permeable. Condensación periférica en segmentos basales lateral y posterior derechos, de base pleural, que puede corresponder a infarto pulmonar. Atelectasias subsegmentarias basales izquierdas. Cuatro nódulos pulmonares de 4, 3, 3 y 2 mm en el segmento anterior del LSD y uno de 3 mm en el segmento superior del LID. Superficies pleurales y pericardio sin alteraciones. Corazón de tamaño normal. Grandes vasos mediastínicos de trayecto y calibre normales. Ateromatosis cálcica aórtica y de arterias coronarias. No se observan linfonodos mediastínicos aumentados de tamaño. Esqueleto torácico sin lesiones.
Impresión: Tromboembolismo pulmonar segmentario bilateral, sin signos de sobrecarga ventricular derecha. Condensación periférica basal derecha, que puede corresponder a foco hemorrágico o infarto pulmonar. Nódulos pulmonares de naturaleza indeterminada. Nota: Se informa al paciente del diagnóstico de tromboembolismo pulmonar y se le indica que debe asistir al Servicio de Urgencia o consultar de inmediato con su médico tratante.